Informe de TC de tórax
Descripción de hallazgos: Se obtuvo contraste adecuado de la arteria pulmonar. No se observa defectos de llene sugerentes de trombo. El tronco de la arteria pulmonar se observa de calibre normal. Cámaras cardíacas discretamente aumentadas de tamaño. Relación VD/VI menor a 1. Aorta de calibre normal, con placas ateromatosas calcificadas en sus paredes. Árbol tráqueo-bronquial principal permeable. Pequeño traqueocele posterolateral derecho. Bronquiectasias en lobulo medio. Pulmones hipoinsuflados. Placas pleurales calcificadas bilaterales, con compromiso de pleura diafragmatica. No se observa linfonodos mediastínicos aumentados de tamaño.
Impresión: Sin evidencias de tromboembolismo pulmonar. Bronquiectasias en lobulo medio. Placas pleurales calcificadas bilaterales, posiblemente por enfermedad pleural relacionada al asbesto.